Hallazgos: Vía aérea principal permeable, con secreciones en el lumen de la tráquea. Engrosamiento bilateral de las paredes bronquiales. No se observa focos de condensación. Enfisema pulmonar de predominio paraseptal bilateral leve. Tenue patrón de atenuación en mosaico pulmonar bilateral que no varía significativamente en adquisiciones en espiración. No se observa derrame pleural ni nódulos pulmonares mayores de 4 mm. Grandes vasos mediastínicos permeables y de calibre conservado. Corazón de tamaño normal. No se observa derrame pericárdico. Linfonodos mediastínicos e hiliares sin cambios significativos, el mayor mide 12 mm de eje menor en el hilio derecho. Secuelas de fracturas costales derechas.
Impresión: Sin variaciones significativas.